Descripción de hallazgos:
Árbol traqueo bronquial principal permeable. Pulmones sin focos de condensación. No se observan nódulos pulmonares de aspecto sospechoso. Superficies pleurales y pericardio sin alteraciones. Corazón de tamaño normal. Grandes vasos mediastínicos de calibre normal. Arteria carótida común izquierda de nacimiento en tronco braquiocefálico, como variación anatómica. Linfonodos mediastínicos de tamaño normal. Lesión de aspecto esclerótico en cuerpo vertebral de T1 y T7 indeterminadas. Una lesión esclerótica de T9 impresiona corresponder a un foco de enostosis. No se observan lesiones de aspecto traumático.

Impresión diagnóstica:
Lesiones escleróticas en cuerpo vertebral de T1 y T7 inespecíficas.